Hallazgos: Artefacto por movimiento respiratorio. Examen técnicamente adecuado, con buena opacificación de la arteria pulmonar y sus ramas. No se observan defectos de llene en el árbol arterial pulmonar compatibles con trombos. Tronco de la arteria pulmonar de 32 mm de diámetro. Cámaras cardiacas de tamaño conservado, con relación VD/VI < 1. Resto de los grandes vasos mediastínicos sin alteraciones. Placas de ateroma calcificadas en la aorta torácica y arterias coronarias. No se observan linfonodos mediastínicos aumentados de tamaño. Superficies pleurales y pericardio sin alteraciones. Árbol traqueo-bronquial principal permeable. Enfisema paraseptal y centroacinar de predominio en lóbulos superiores. Opacidad subpleural en el segmento posterior del lòbulo superior derecho. No se identifican imágenes de condensación. Esqueleto torácico sin lesiones. Ascenso del hemidiafragma izquierdo.
Impresión: Examen sin evidencias de tromboembolismo pulmonar. Leve aumento del calibre del tronco de la arteria pulmonar que puede estar en contexto de hipertensión pulmonar. Enfisema pulmonar. Opacidad subpleural del lóbulo superior derecho que se sugiere controlar. Ascenso del hemidiafragma izquierdo. Ateromatosis aórtica y de arterias coronarias.